Hallazgos:
Vía aérea principal permeable. No se observan focos de condensación. Nódulo pulmonar sólido de 5 mm en el segmento basal posterior del lóbulo inferior derecho (imagen 202). Otro nódulo de 8 mm parcialmente calcificado en el segmento posterior del lóbulo superior derecho (imagen 127). Atelectasias en banda bibasales asociadas a dilatación bronquial. Superficies pleurales y pericardio sin alteraciones. Corazón de tamaño normal. Placas de ateroma parcialmente calcificadas en coronarias y aorta. Grandes vasos mediastínicos de trayecto normal. Arteria pulmonar aumentada de diámetro, mide 33 mm. No se observan linfonodos mediastínicos aumentados de tamaño. Pequeño nódulo tiroideo calcificado a derecha. Múltiples lesiones osteolíticas en los cuerpos vertebrales dorsales y cervicales, también en el esternón, escápulas, porciones visibles de húmeros y clavículas. Secuela de fractura del arco anterior de la tercera costilla derecha. Pequeño nódulo en el tejido adiposo subcutáneo profundo preesternal de 8 mm, inespecífico. Colelitiasis. Litiasis renal derecha.

Impresión diagnóstica:
Múltiples lesiones osteolíticas, concordantes con diagnóstico de mieloma. Nódulos pulmonares derechos, inespecíficos. Dilatación del tronco de la arteria pulmonar. Ateromatosis aortica y coronaria. Colelitiasis. Litiasis renal derecha.